TC de tórax

Hallazgos:
Tráquea y bronquios de calibre normal, permeables. Atelectasia en língula sin variación. Nódulo subpleural de 3 mm en lóbulo medio, sin variación No se han agregado lesiones nodulares pulmonares ni áreas de condensación. No hay evidencias de derrame pleural. Corazón de tamaño normal. Arteria pulmonar de calibre conservado. Aorta calibre y trayecto normales, con placa de ateroma calcificada en las paredes. Troncos vasculares supraaórticos sin variación. No se han agregado adenopatías en mediastino. Persiste nódulo tiroideo de 7 mm, sin variación. No se han agregado lesiones óseas destructivas.

Impresión diagnóstica:
Pequeño nódulo en lóbulo medio, estable. No hay variaciones significativas respecto del control tomográfico previo.